TC de tórax

Hallazgos:
Árbol traqueo-bronquial principal permeable. Parénquima pulmonar de volumen normal, con alteración de la arquitectura, caracterizada por fino retículo y en vidrio esmerilado concordante, asociado a bronquiectasias y bronquiolectasias por tracción, de distribución subpleural predominio basal. No se observa panalización. No se observan imágenes de condensación ni nódulos sospechosos. Superficies pleurales y pericardio sin alteraciones. Grandes vasos mediastínicos de trayecto habitual. El tronco de la arteria pulmonar mide 32 mm. , al igual que la aorta ascendente. Ateromatosis calcificada aortocoronaria. No se observa adenopatías mediastínicas aumentadas de tamaño. Linfonodo paratraqueal derecho bajo de 9 mm. No se observa lesiones óseas destructivas ni infiltrativas.

Impresión:
Enfermedad pulmonar intersticial con fibrosis, patrón de posible UIP. Dilatación leve del tronco de arteria pulmonar, se sugiere descartar hipertensión pulmonar.